Hallazgos: Vía aérea central permeable. Extensas opacidades parcheadas en vidrio esmerilado de predominio periférico que comprometen todos los segmentos pulmonares, asociadas a pequeños focos de condensación en el aspecto posterior de lóbulos superiores e inferiores, algunos de ellos con morfología en atolón. Superficies pleurales y pericardio sin alteraciones. Corazón de tamaño normal. Grandes vasos mediastínicos de trayecto y calibre normal. Placas de ateroma cálcicas en la pared de la aorta descendente y carótida común izquierda. Adenopatías subcarinales y paratraqueal inferior derecha de hasta 20 mm. No se observa lesiones óseas de aspecto agresivo. Disminución de la densidad hepática.
Impresión diagnóstica: Hallazgos pulmonares altamente sugerentes de neumonía por COVID-19. Adenopatías mediastínicas, de aspecto reactivo. Ateromatosis aórtica y de troncos supraaórticos. Esteatosis hepática difusa.